Informe de TC de tórax

Hallazgos:
Árbol traqueo-bronquial principal permeable. Pulmones adecuadamente insuflados, sin imágenes de condensación ni nódulos sospechosos. Nódulo sólido triangular, periférico de 4 mm (imagen 264), en el segmento anteromedial del lóbulo inferior derecho, que impresiona corresponder a un linfonodo intrapulmonar. No hay derrame pleural ni pericárdico. Corazón de tamaño normal. Grandes vasos mediastínicos de trayecto y calibre normales. No se observan linfonodos mediastínicos aumentados de tamaño. Esqueleto torácico sin lesiones aspecto agresivo.

Impresión:
Examen sin hallazgos patológicos.